Informe de TC de tórax

Descripción de hallazgos:
Tubo orotraqueal bien situados a 50 mm de la carina, árbol traqueo-bronquial principal permeable. Pulmones hipoinsuflados, con atelectasias bibasales y extenso enfisema centrolobulillar y paraseptal. Gran masa de aspecto neoplásico de base de pleural anterior izquierda que compromete principalmente la pared torácica y los arcos anteriores de la tercera y cuarta costilla izquierda. Desplaza y comprime las ramas arteriales y bronquiales para los segmentos lingulares, además desplaza el músculo pectoral mayor hacia anterior, comprometiendo parte del tejido celular subcutáneo vecino. No se observa derrame pleural ni neumotórax. Corazón de tamaño normal. Ateromatosis aortocoronaria. Como variante anatómica la arteria carótida común izquierda se origina en un tronco común con la carótida contralateral y la arteria subclavia derecha. No se identifican adenopatías. El estudio ventana ósea muestra múltiples pequeñas lesiones líticas que comprometen cuerpos vertebrales y arcos costales.

Impresión:
Masa de base pleural izquierda, de aspecto neoplásico que compromete estructuras óseas y partes blandas vecinas considerar dentro del diagnóstico diferencial un plasmocitoma. El compromiso lítico del esqueleto axial puede estar en contexto de un mieloma múltiple.